INFORME DE TC DE TÓRAX
HALLAZGOS: Arbol traqueobronquial principal permeable. Pulmones bien insuflados. No se observa nódulos pulmonares. Superficies pleurales sin alteraciones. Grandes vasos mediastínicos de calibre y trayecto normal. Corazón de tamaño normal. Linfonodos mediastínicos de características conservadas. Pared torácica sin alteraciones.
IMPRESIÓN: Examen sin hallazgos sugerentes de diseminación pulmonar.